Descripción de hallazgos: Árbol traqueo-bronquial principal permeable. Atelectasia pasiva del lóbulo inferior derecho. Banda de aspecto cicatricial , y tenues opacidades centrolobulillares con aspecto de bronquiolitis en el segmento apical del LSD. No se observan imágenes de condensación. Moderado derrame pleural derecho, sin loculaciones. Pericardio sin alteraciones. Corazón de tamaño aumentado, infarto parcialmente calcificado de la pared lateral del VI, calcificación del músculo papilar inferior. Cambios por cirugía de revascularización miocárdica.. Severa calcificaciones ateromatosas coronarias. Calcificación leve de la válvula aórtica. Grandes vasos mediastínicos de trayecto y calibre normales. Abundantes placas calcificadas aorticas y de vasos supraaorticos. Linfonodos calcificados paratraqueal inferior derecho de hasta 10 mm de diámetro menor. Adenopatía paratraqueal inferior izquierda de hasta 10 mm de diámetro menor. Tiroides con leve aumento de su tamaño. Esqueleto torácico sin lesiones traumáticas ni infiltrativas evidentes. Suturas de esternotomía continuas.
Impresión: Derrame pleural derecho moderado con atelectasia pasiva del lóbulo inferior derecho. Adenopatía paratraqueal inferior. Banda de aspecto cicatricial y foco de bronquiolitis del segmento apical del LSD. Ateromatosis calcificada coronaria, aortica y de vasos supraaorticos. Secuelas de infarto de pared lateral del VI. Bocio.